Descripción de hallazgos:
Árbol traqueo-bronquial principal permeable. Bronquiectasias cilíndricas en segmento apicoposterior izquierdo, lóbulo medio y língula. Imagen nodular por secreción endobronquial en bronquio para el lóbulo medio, que se elimina post maniobra de tos. Tenue patrón en vidrio esmerilado con distribución en mosaico, más marcado en lóbulo medio y língula, que se exacerba en espiración, bandas atelectásicas en língula. Nódulo sólido de forma irregular en segmento posterior del lóbulo superior derecho, de 7 mm (imagen 121). Opacidades en línea retractiles en ambos vértices pulmonares con finas calcificaciones y dilatación algunos bronquios, de aspecto cicatricial. Algunas opacidades centrolobulillares en árbol en brote dispersas con aspecto de bronquiolitis. Superficies pleurales y pericardio sin alteraciones. Corazón de tamaño normal. Grandes vasos mediastínicos de trayecto y calibre normales. No se observan linfonodos mediastínicos aumentados de tamaño. Leve espondilosis dorsal. INPRESIÓN: Enfermedad difusa de la vía aérea caracterizada por bronquiectasias, atrapamiento aéreo, impactación mucosa y focos de bronquiolitis. La agrupación de alteraciones en lóbulo medio y língula plantea infección crónica por micobacteria atípica. Nódulo pulmonar de lóbulo superior derecho, de naturaleza indeterminada.